Hallazgos: Árbol traqueo-bronquial principal permeable. Tráquea de morfología alargada en sentido anteroposterior, con algunos pequeños divertículos. Foco de condensación que compromete el segmento superior del lóbulo inferior derecho y en menor medida a los segmentos basales posterior y basal medial del mismo lóbulo. Moderado a severo enfisema de predominio centrolobulillar, confluente, más evidente en ambos lóbulos superiores. Nódulo sólido de aproximadamente 29 mm de diámetro, lobulado, en la periferia del lóbulo medio (imagen 163). No se identifican otros nódulos sólidos sospechosos mayores de 3 mm. Atelectasia subsegmentaria de la língula. No se observa derrame pleural. Corazón de tamaño normal, calcificaciones coronarias. Grandes vasos mediastínicos de trayecto y calibre normales. Ateromatosis aórtica y de vasos supraaórticos No se observan linfonodos mediastínicos aumentados de tamaño. Esqueleto torácico sin lesiones destructivas, con leves cambios degenerativos multisegmentarios.
Impresión: Foco de condensación del lóbulo inferior derecho. Nódulo sólido en el lóbulo medio, de naturaleza indeterminada. Enfisema pulmonar confluente. Ateromatosis aórtica.